Tomografía computada de tórax

Hallazgos:
Examen técnicamente adecuado, con buena opacificación de la arteria pulmonar y sus ramas. Pequeño defecto de llene parcial en arteria pulmonar principal derecha, periférico y redondeado, que forma ángulo obtusos con la pared del vaso y presenta aparente continuidad con masa mediastínica. Tronco de la arteria pulmonar de 24 mm de diámetro. No se identifican signos sobrecarga ventricular derecha. Cámaras cardiacas de tamaño conservado, con relación VD/VI < 1. Gran masa neoplásica de densidad partes blandas en el mediastino anterior, la cual comprime la vena cava superior produciendo severa disminución de su lumen el cual alcanza hasta 2 mm de diámetro. También comprime y colapsa la vena ácigos, el envuelve en más de 180° el arco aórtico, del tronco la arteria pulmonar, la arteria vertebral izquierda, la arteria braquiocefálica derecha y la arteria pulmonar derecha, La masa descrita contacta el pericardio superior sin un claro plano de clivaje con este por inferior y por anterior del esternón, Linfonodo hiliar derecho aumentado de tamaño de hasta 17 mm en la cadena mamaria derecha de hasta 8 mm. Se identifica derrame pleural. Árbol traqueo-bronquial principal permeable. Pulmones adecuadamente insuflados, sin imágenes de condensación. Nódulo pulmonar sólido de 8 mm, cisural, en el segmento anterior de la língula (imagen 177). No se identifican otros nódulos pulmonares mayores de 5 mm de diámetro. ni nódulos. Esqueleto torácico sin lesiones traumáticas ni destructivas evidentes.

Impresión:
Defecto de llene periférico en arteria pulmonar principal derecha sugerente de invasión tumoral vs tromboembolismo pulmonar adherido a la pared vascular. Adenopatía en hilio pulmonar derecho y cadena mamaria derecha. Nódulo pulmonar sólido en la língula, indeterminado.